Tomografía computada de tórax

Hallazgos:
Árbol traqueo-bronquial principal permeable. Escasas secreciones traqueobronquiales. No se observan focos de condensación. Pequeño nódulo pulmonar sólido subpleural de 6 mm en el segmento basal lateral del lóbulo inferior izquierdo (199), inespecífico. Corazón de tamaño normal. Superficies pleurales y pericardio sin alteraciones. No se observan adenopatías mediastínicas ni hiliares. Grandes vasos mediastínicos de trayecto y calibre normal. Pequeñas placas calcificadas en el arco aórtico. Esqueleto torácico sin lesiones óseas destructivas ni traumáticas evidentes.

Impresión:
Leve ateromatosis aórtica. No se identifican adenopatías en el tórax.